TC DE TÓRAX
DESCRIPCIÓN DE HALLAZGOS: Se compara con tomografía previa del 2-10-2010 Han aparecido varias lesiones focales escleróticas en cuerpos vertebrales y arcos costales. La de mayor tamaño y aspecto más agresivo se ubica en el arco anterior de la tercera costilla izquierda , presenta importante reacción perióstica y componente de partes blandas asociado que desplaza la superficie pleural y los planos musculares adyacentes de la pared torácica. También se observa aparición de algunos nódulos pulmonares pequeños. Árbol traqueobronquial principal permeable. No se observa linfonodos mediastínicos aumentados de tamaño. Corazón de tamaño normal. Derrame pericardico laminar. Placas ateromatosas calcificadas en aorta y arterias coronarias.